TC de tórax
Hallazgos: Árbol traqueo bronquial principal permeable. No se observa imágenes de condensación. Persisten los múltiples nódulos pulmonares de distribución al azar, compatibles con metástasis, la mayoría de similar tamaño que en examen previo; tres se observan de menor tamaño, el nódulo del segmento superior del lóbulo inferior derecho, en la actualidad mide 14 mm (medía 18 mm), del segmento lateral del lóbulo medio de 7 a 4 mm (imagen 162) y el del segmento lingular inferior, mide 10 mm (medía 12). Superficies pleurales y pericardio sin alteraciones. No se observa derrame. Corazón de tamaño normal. Grandes vasos mediastínicos de trayecto y calibre normal. Ateromatosis coronaria. Catéter reservorio en región supraclavicular derecha con extremo distal en aurícula derecha. Linfonodos hiliares derechos de hasta 10 mm, sin cambios. Adenopatías axilares izquierdas de hasta 16 mm. Han aumentado de tamaño algunos linfonodos paracardíacos derechos hasta 11 mm. No se observa lesiones óseas destructivas en esqueleto torácico.
Impresión: Disminución de tamaño de tres nódulos pulmonares en control. Adenopatías hiliares derecha, sin cambios. Adenopatías axilares izquierdas y paracardíacas derechas. Ateromatosis coronaria.